Descripción de hallazgos:
Árbol tráqueo-bronquial principal permeable. Pulmones bien insuflados, sin imágenes de condensación. Se observa patrón reticular fino en la periferia de ambos lóbulos inferiores, aumentando hacia las bases. Nódulo de 3 mm en segmento posterior de LSD. No se observa derrame pleural. Grandes vasos mediastínicos de trayecto y calibre normal. Tronco de arteria pulmonar mide 25 mm. Corazón de tamaño normal. No se observa linfonodos mediastínicos aumentados de tamaño.

Impresión:
Pequeño nódulo en lóbulo superior derecho. Signos de enfermedad pulmonar intersticial, sin patrón de especificidad.